Hallazgos: Árbol traqueo-bronquial principal permeable. Pulmones sin imágenes de condensación. Pequeño nódulo pulmonar sólido de 4 mm en el segmento basal posterior del LII (imagen 210), que aparentemente corresponde al nódulo descrito en tomografía de abdomen y pelvis de octubre de 2017 y que no presentaría cambios significativos. Otro nódulo sólido subpleural poligonal de 5 mm en el segmento lateral del LM (imagen 156), con aspecto de linfonodo intrapulmonar. No se identifica otros nódulos. Superficies pleurales y pericardio sin alteraciones. Corazón de tamaño normal. Grandes vasos mediastínicos de trayecto y calibre normales. No se observa linfonodos mediastínicos aumentados de tamaño. Esqueleto torácico sin lesiones traumáticas ni infiltrativas evidentes.
Impresión: Pequeño nódulo pulmonar del lóbulo inferior izquierdo, inespecífico.